Tomografía computada de tórax

Hallazgos:
Tráquea y bronquios principales permeables. Masa pulmonar en lóbulo inferior izquierdo de aproximadamente 60 x 52 mm en el plano axial, con realce heterogéneo, por presencia de numerosas áreas hipodensas de aspecto líquido, del que en el determina obstrucción de las estructuras bronquiales segmentarias y subsegmentarias. Esta masa se acompaña de varios nódulos sólidos periféricos en el mismo lóbulo y engrosamiento pleural nodular difuso ipsilateral. Leve derrame pleural izquierdo. En el pericardio se observa también múltiples pequeños nódulos sólidos. No se observa derrame pericárdico. Adenopatías mediastínicas paratraqueales superiores e inferiores derechas, inferiores izquierdas, prevasculares y hiliares bilaterales, la más grande de estas mide 18 mm en su eje menor. También hay adenopatías en cadena mamaria interna izquierda de 5 mm. Mínimo enfisema pulmonar paraseptal. Corazón de tamaño normal. Grandes vasos mediastínicos de trayecto y calibre normales. Espondilosis dorsal y secuelas de fracturas claviculares, resto del esqueleto torácico sin lesiones. Aumento de tamaño del lóbulo tiroideo derecho, con realce heterogéneo y extensión al mediastino superior. En la zona abdominal visible destaca quiste hepático de 35 mm en el segmento IV.

Impresión diagnóstica:
Masa pulmonar del lóbulo inferior izquierdo y engrosamiento pleural nodular izquierdo de aspecto neoplásico, asociada a adenopatías mediastinicas e hiliares bilaterales y de la cadena mamaria interna izquierda y leve derrame pleural izquierdo. Bocio endotorácico. Mínimo enfisema pulmonar.